TC de tórax
Hallazgos: Cambios quirúrgicos de reemplazo valvular aórtico más raíz aórtica - aorta ascendente. Resto de la aorta torácica presenta trayecto y calibre conservados, con algunas placas ateromatosas parcialmente calcificadas que comprometen además algunos troncos supraaórticos. No se observa flap de disección ni cambios inflamatorios perivasculares. Tampoco se observa colecciones perivalvulares. El origen de las arterias coronarias es amplio y se encuentra permeable, así como el de los troncos supraaórticos. Tronco de la arteria pulmonar de 24 mm de diámetro. Corazón de tamaño normal, con leve aumento de grosor de las paredes del VI. No se identifica adenopatías mediastínicas ni hiliares. Líquido laminar en el mediastino anterior, de aspecto postquirúrgico. No se observa colecciones mediastínicas. Superficies pleurales sin alteraciones, mínimo derrame pericárdico. Árbol traqueo-bronquial principal permeable. Leve engrosamiento bronquial. Bandas atelectásicas bibasales, sin imágenes de condensación ni nódulos sospechosos. Pequeña lesión de aspecto no agresivo en el cuerpo vertebral de C7 y T6. Secuelas de fracturas costales posteriores derechas. Alambres de esternotomía continuos, la quinta asa se encuentra ubicada sólo en el fragmento derecho del cuerpo esternal.
Impresión: Cambios postquirúrgicos en raíz aórtica y aorta ascendente. Ateromatosis aórtica. Hipertrofia ventricular izquierda.